TC de tórax

Hallazgos:
Se compara con examen previo del 30.09.2009 Tráquea y bronquios principales permeables y de calibre normal. Los nódulos pulmonares no presentan variación en su tamaño. No se observa derrame pleural. En el mediastino los grandes vasos tienen configuración y calibre normal. No se observan linfonodos hiliares o mediastínicos aumentados de tamaño.

Impresión diagnóstica:
Nodulos pulmonares estables en tamaño. /addendum 1/22/2010 Addendum escrito por: a 5 mm de diámetro en examen del 30.09.2009 y que posteriormente disminuyeron a 3 mm de diámetro en control del 15.12.2009, actualmente no presentan cambios en su tamaño (3 mm). El nódulo del segmento posterior del lobulo superior derecho que habia aumentado de tamaño a 5 mm y que posteriormente redujo su tamaño a 3 mm, no presenta cambios en el control actual (3 mm). Los restantes nodulos pulmonares, que no han presentado cambios de tamaño en los controles previos, no sobrepasan los 2 a 3 mm de diámetro.